Tomografía computada de tórax

Descripción de hallazgos:
Árbol tráqueo-bronquial principal permeable. Nódulo sólido de 9 mm de contornos mamelonados, bien definido, en el segmento apical del LSD (imagen 28). Dos nódulos de 5 mm, localizados en el segmento posterior del LSD (imagen 45). Pequeños nódulos sólidos de hasta 3 mm periféricos en los lóbulos superiores. Mínimo enfisema paraseptal, mayor en lóbulos superiores. Aumento de calibre de la aorta ascendente hasta 43 mm. Ateromatosis aortocoronaria Corazón de tamaño normal. Pericardio de aspecto conservado. No se observa derrame pleural. Linfonodos mediastínicos de hasta 11 mm a nivel paratraqueal inferior derecho. Pequeña hernia hiatal por deslizamiento. Esqueleto sin lesiones destructivas. Disminución de altura de cuerpos vertebrales dorsales medios y espondilosis.

Impresión:
Nódulos pulmonares bilaterales de aspecto indeterminado. Dilatación de aorta ascendente y ateromatosis aortocoronaria. Mínimo enfisema pulmonar.